Tomografía computada de tórax
Hallazgos: Vía aérea principal permeable, con secreciones en el lumen de la tráquea. Atelectasia parcial de los lóbulos medio e inferior derecho, con disminución de calibre del lumen del bronquio intermedio y contenido hipodenso en el bronquio lobar inferior derecho, posiblemente secreciones. Atelectasias subsegmentarias en el lóbulo inferior izquierdo. No se observa focos de condensación ni nódulos pulmonares de carácter sospechoso. Leve engrosamiento septal liso pulmonar bilateral. No se observa derrame pleural. Leve dilatación del tronco arterial pulmonar, mide 31 mm, también hay leve dilatación de sus ramas principales. Calcificaciones parietales en la aorta. Corazón de tamaño normal. Calcificaciones coronarias. No se observa derrame pericárdico. Linfonodos mediastínicos de tamaño normal, algunos derechos calcificados. No se observa lesiones óseas destructivas. Acentuados cambios degenerativos glenohumerales bilaterales. Calcificaciones puntiformes mamarias izquierdas.
Impresión diagnóstica: Atelectasia de lóbulos medio e inferior derecho. Algunos signos de edema pulmonar. Leve dilatación de la arteria pulmonar. Ateromatosis aortocoronaria.